TOMOGRAFÍA COMPUTADA DE TÓRAX

HALLAZGOS:
Arbol tráqueo bronquial principal permeable. Engrosamiento septal y algunas áreas de retículo intralobulillar, asociado a bronquiectasias y bronquiolectasias arrosariadas por tracción sobretodo en LM, de distribución predominantemente peribroncovascular, sin gradiente cráneo - caudal ni focos de panalización. Han disminuido significativamente las opacidades en vidrio esmerilado presentes en el estudio previo. Se ha hecho evidente una tenue opacidad alveolar peribroncovascular en el segmento apical de lóbulo superior derecho. Enfisema paraseptal y centrolobulillar de predominio en lóbulos superiores, sin cambios. No se observan focos de condensación ni nódulos sospechosos. Cambios postquirúrgicos del lóbulo superior derecho y lóbulo medio. No se observa derrame pleural. Pericardio sin alteraciones. Corazón de tamaño normal. Grandes vasos mediastínicos de trayecto y calibre normales. Adenopatías hiliares bilaterales sin cambios significativos respecto a estudio previo. Disminución de tamaño de los linfonodos mediastínicos. Nódulo sólido de 6 mm en el mediastino anterior a nivel del tronco arteria pulmonar, que puede corresponder a linfonodo. Esqueleto torácico sin lesiones traumáticas nidestructivas. Pequeño nódulo tiroideo derecho, sin cambios.

IMPRESIÓN DIAGNÓSTICA:
Enfermedad intersticial difusa con fibrosis, con patrón inconsistente con UIP, con significativa disminución del vidrio esmerilado bilateral respecto al examen previo. Tenue foco de relleno alveolar en el lóbulo superior izquierdo, posiblemente de origen inflamatorio. Adenopatías hiliares sin cambios y disminución de tamaño de los linfonodos mediastínicos. Resto sin cambios significativos.